Hallazgos:
Algunas secreciones en el aspecto dependiente del lumen del tercio medio de la tráquea. Pulmones adecuadamente insuflados. En el segmento basal posterior del pulmón izquierdo se identifica una imagen cistoídea de 12 mm, no presente en estudio previo, asociada a atenuación en vidrio esmerilado adyacente, que pudiera estar en el contexto de laceración pulmonar y focos contusos. Leve neumotórax basal anterior izquierdo. Fractura de la octava y novena costilla izquierdas, sin desplazamiento ni angulación significativos. Corazón de tamaño normal. Grandes vasos mediastínicos de trayecto y calibre normales. No se observan linfonodos mediastínicos aumentados de tamaño. No se observa derrame pleural ni pericárdico.

Impresión:
Imagen cistoídea basal izquierda asociada a atenuación en vidrio esmerilado adyacente, que puede estar en el contexto de laceración pulmonar y focos contusos. Leve neumotórax basal anterior izquierdo. Fractura de la octava y novena costilla izquierdas.